TOMOGRAFÍA COMPUTADA DE TÓRAX

DESCRIPCIÓN DE HALLAZGOS:
Examen limitado por la presencia de material de contraste baritado retenido en esófago. El examen confirma una dilatación difusa del esófago torácico, que presenta nivel hidroaéreo y material de contraste baritado remanente en su segmento caudal. El diámetro se afina bruscamente en la unión gastroesofágica, sin demostrarse lesión proliferativa en la condiciones del estudio. No hay adenopatías mediastínicas. Corazón y grandes vasos mediastino de calibre y trayecto normal. Vía aérea principal permeable. No se observa focos de condensación. Tenues opacidades en vidrio esmerilado peribroncovasculares y periféricas bilaterales, principalmente en el lóbulo superior derecho y língula, que pueden ser de origen inflamatorio. No se identifica nódulos pulmonares sospechosos ni derrame pleural. Esqueleto torácico sin lesiones destructivas.